Tomografía computada de tórax

Hallazgos:
Marcapaso en región pectoral izquierda, con electrodos contínuos con extremos distales en orejuela derecha y ventrículo derecho en el tercio apical. Tráquea y bronquios principales permeables. Leve dilatación bronquial cilíndrica en los lóbulos inferiores y lóbulo medio. No se observa nódulos de morfología sospechosa. No se observa derrame, neumotórax ni condensación. Tampoco hay signos de enfermedad pulmonar intersticial. Trazas de enfisema centroacinar. Engrosamiento pleural nodular bilateral, el de mayor tamaño en el aspecto anterior de la 4 costilla derecha, irregular y con calcificación de 13 mm, otros de menor tamaño, comprometiendo la pleura mediastínica bibasales y las superficies diafragmáticas. Nódulo en mediastino anterior, de densidad homogénea, bordes definidos y lobulados, que mide 21 mm en su eje mayor, no presenta calcificaciones ni alteraciones del tejido adiposo circundante, tampoco contacta los grandes vasos ni el pericardio. No se observaron adenopatías. Corazón de tamaño normal. Sin derrame pericárdico. Grandes vasos mediastínicos de trayecto y calibre normal. Ateromatosis con placas calcificadas en aorta, vasos coronarios y supraaórticos. Cambios degenerativos de columna lumbar. Esqueleto torácico sin lesiones infiltrativas. Clips quirúrgicos en lecho vesicular. Cálculo renal izquierdo en tercio inferior, que mide 12 mm y densidad de 1397 UH, no obstructivo. En tercio medio se observa aumento de volumen del parénquima renal, que podría corresponder quiste renal.

Impresión diagnóstica:
Nódulo en mediastino anterior que podría corresponder a timoma. Engrosamiento pleural nodular bilateral altamente sugerente enfermedad pleural relacionada a asbesto. Ateromatosis aortocoronaria. Algunas bronquiectasias bibasales. Nefrolitiasis y quiste renal izquierdo.